Descripción de hallazgos:
Vía aérea principal permeable. No se observa imágenes de condensación. No se observa derrame pleural ni neumotórax. Grandes vasos mediastínicos de trayecto y calibre normales. Corazón de tamaño normal. No se observa linfonodos mediastínicos ni hiliares mayores de 10 mm.

Impresión diagnóstica:
Examen sin hallazgos patológicos.